Descripción de hallazgos:
Vía aérea principal permeable. Pulmones sin imágenes de condensación ni nódulos pulmonares sospechosos. Engrosamiento septal liso y del intersticio axial difuso bilateral con cierto predominio apical asociado a escasas imágenes en vidrio esmerilado peribroncovasculares. Leve enfisema centrolobulillar bilateral de predominio apical. Leve derrame pleural bilateral, mayor a derecha. Leve derrame pericárdico. Corazón de tamaño levemente aumentado, con crecimiento de la aurícula izquierda. Grandes vasos mediastínicos de trayecto y calibre normales. Linfonodos mediastínicos aumentados de tamaño hasta 16 mm. Esqueleto torácico sin lesiones traumáticas ni infiltrativas evidentes.

Impresión:
Hallazgos compatibles con edema pulmonar. Leve derrame pleural bilateral, mayor a derecha. Leve derrame pericárdico. Leve enfisema centrolobulillar. Adenopatías mediastínicas.